Descripción de hallazgos:
Examen técnicamente limitado por artefacto de movimiento. Tubo de traqueostomía a 35 mm de la carina. Aorta torácica de calibre normal, sin flaps de disección, hematomas intramurales ni úlceras penetrantes. Mide 34 mm a nivel de la aorta ascendente. Tronco de la arteria pulmonar de 29 mm de diámetro. No se observan defectos de llene en el árbol arterial pulmonar compatibles con trombos. Aumento de tamaño de las cámaras cardíacas en forma global. Adecuada relación VD/VI < 1. Se observa una pequeña rama accesoria de la vena pulmonar izquierda con contenido hipodenso en su interior. DAI subcutáneo en región pectoral izquierda, presenta electrodos con extremo distal en aurícula derecha, ventrículo derecho y pared del ventrículo izquierdo a través de rama tributaria del seno coronario. No se observan linfonodos mediastínicos aumentados de tamaño. Superficies pleurales y pericardio sin alteraciones. Pulmones hipoinsuflados, con condensaciones de los segmentos posteriores de ambos campos pulmonares, asociado a vidrio esmerilado difuso y engrosamiento septal. Esqueleto torácico sin lesiones traumáticas ni infiltrativas evidentes.

Impresión:
Examen sin evidencias de tromboembolismo pulmonar. Focos de condensación bilaterales y engrosamiento septal en contexto de edema pulmonar. Trombo en pequeña rama aberrante de vena pulmonar izquierda. Cardiomegalia.